Tomografía computada de tórax

Hallazgos:
Examen técnicamente adecuado, con buena opacificación de la arteria pulmonar y sus ramas. No se observan defectos de llene en el árbol arterial pulmonar compatibles con trombos. Tronco de la arteria pulmonar de 27 mm de diámetro. Cámaras cardiacas de tamaño conservado, con relación VD/VI < 1. Calcificaciones coronarias y en el plano valvular mitral. Leve derrame pericárdico. Aorta de calibre normal, con ateromatosis cálcica en el arco aórtico, aorta descendente y vasos supraaórticos. Adenopatías paratraqueales derechas y subcarinales de hasta 17 mm. Derrame pleural bilateral laminar. Árbol traqueo-bronquial principal permeable. Pulmones adecuadamente insuflados, sin imágenes de condensación ni nódulos sospechosos. Engrosamiento septal de predominio en lóbulos superiores y tenues opacidades en vidrio esmerilado de contornos definidos. Imágenes de aspecto quístico, con contenido aéreo, subpleurales, en el LID. Finas bandas atelectásicas en ambos lóbulos inferiores y la língula. Fractura antigua compresiva del cuerpo vertebral de T12, con acuñamiento anterior. Cambios degenerativos del esqueleto torácico. Fracturas costales bilaterales con signos de consolidación. Lesión focal hipodensa del lóbulo hepático izquierdo.

Impresión:
Examen sin evidencias de tromboembolismo pulmonar. Hallazgos imagenológicos no sugerentes de neumonía por Covid. Cardiomegalia. Edema del intersticio pulmonar. Las opacidades en vidrio esmerilado pueden estar en ese contexto. Ateromatosis aortocoronaria y del plano valvular mitral. Leve derrame pericárdico y pleural bilateral. Adenopatías paratraqueales y subcarinales.